Hallazgos: Tráquea y bronquios principales permeables. Opacidades reticulares intralobulillares bilaterales de distribución bibasal y periférica con gradiente ápico basal, asociado a algunas bronquiolectasias y tenue vidrio esmerilado. No se observan fenómenos de panalización. Nódulos calcificados hacia ambas bases pulmonares, todos menores de 3 mm., de aspecto benigno. Corazón de tamaño normal. No se observa derrame pericárdico. Grandes vasos mediastínicos de trayecto y calibre normales. No se observa linfonodos mediastínicos aumentados de tamaño. No se observa derrame pleural. Nódulo tiroídeo izquierdo de 12 mm. No se observa lesiones óseas destructivas. Vía biliar extrahepática de calibre aumentado hasta 8 mm. Disminución difusa de la densidad del parénquima hepático, compatible con esteatosis
Impresión: Enfermedad pulmonar difuso fibrótica con patrón posible de UIP. Nódulo tiroídeo izquierdo que se sugiere estudiar en forma dirigida. Leve dilatación de la vía biliar extrahepática sin factor obstructivo evidente. Esteatosis hepática.